Tomografía computada de tórax

Hallazgos:
Examen técnicamente adecuado, con buena opacificación de la arteria pulmonar y sus ramas. No se observan defectos de llene en el árbol arterial pulmonar compatibles con trombos. Tronco de la arteria pulmonar de 30 mm de diámetro. Cámaras cardiacas de tamaño conservado, con relación VD/VI < 1. Grandes vasos mediastínicos sin alteraciones. Hipoplasia de la arteria vertebral derecha. No se observan linfonodos mediastínicos aumentados de tamaño. Pericardio sin alteraciones. Derrame pleural laminar a izquierda. Árbol traqueo-bronquial principal permeable. Atelectasias parciales de ambos lóbulos inferiores, mayor a izquierda. Banda atelectasica en la lingula. No se observan nódulos pulmonares mayores a 4 mm. Esqueleto torácico sin lesiones. Aumento del tamaño de la glándula tiroides, a expensas del lóbulo derecho, puede caracterizarse de mejor manera, mediante ultrasonido.

Impresión:
Examen sin evidencias de tromboembolismo pulmonar. Derrame pleural laminar a izquierda. Leve dilatación del tronco de la arteria pulmonar.